TC de tórax

Descripción de hallazgos:
Vía aérea principal permeable. No se observa focos de condensación. Nódulo pulmonar sólido de 7 mm en el segmento apicoposterior del lóbulo superior izquierdo (imagen 104). Pequeño nódulo de 3 mm en el segmento basal lateral del lóbulo inferior derecho (imagen 206). Superficie pleural sin lesiones, no se observa derrame. Grandes vasos mediastínicos permeables y de calibre normal. Corazón de tamaño normal, no se observa derrame pericárdico. Presencia de tejido tímico en mediastino anterior, posiblemente por hiperplasia. Adenopatías paraesofágica izquierda de 14 mm y retrocrural derecha de 18 mm en su eje menor. No se observa lesiones óseas destructivas.

Impresión:
Nódulos pulmonares bilaterales de naturaleza indeterminada. Adenopatías mediastínicas.